Informe de TC de tórax
Hallazgos: Tubo traqueal con el extremo distal en la tráquea cervical distal, de aproximadamente 4 cm. de la carina. Catéter de arteria pulmonar ingresando por vía yugular derecha, con dos extremos, que se encuentran adosados a la pared anterior de la rama principal izquierda de la arteria pulmonar. No observo derrame pericárdico. Pulmones poco insuflados, con extensas opacidades parchadas de relleno alveolar de distribución preferente peribronquial. Atelectasias pasivas de segmentos posteriores de lóbulos inferiores. No observo derrame pleural. Ambos hemidiafragmas elevados por la presencia de abundante ascitis abdominal. Sonda enteral por esófago torácico con extremo distal dirigido al abdomen. Material hiperdenso en estructuras serpinginosas en torno al esófago distal que deben corresponder a várices esofágicas tratadas. Aumento de calibre de la aorta ascendente que alcanza 4.3 cm., en el arco aórtica y una variante de origen conjunto del tronco arterial braquio-cefálico y la carótida izquierda.
Impresión: Patrón de relleno alveolar multifocal, sugerente de bronconeumonía. Ubicación de tubo traqueal más alta que lo habitual. Abundante ascitis, signos de daño hepático crónico, elevación secundaria a ambos hemidiafragmas. Dilatación de la aorta ascendente.